Hallazgos: Árbol tráqueo-bronquial principal permeable. Grandes vasos mediastínicos de trayecto y calibre normal. Tronco de la arteria pulmonar de diámetro normal, mide 24 mm. Pulmones bien insuflados, sin imágenes de condensación. Nódulo pulmonar de 3 mm en el lóbulo superior izquierdo, de características indeterminadas, sin cambios significativos. No se observa derrame pleural. No se observa linfonodos mediastínicos aumentados de tamaño. Corazón de tamaño normal. Pericardio de aspecto normal.
Impresión: Nódulo pulmonar de aspecto indeterminado en lóbulo superior izquierdo sin variaciones.